Informe de TC de tórax

Descripción de hallazgos:
Aorta torácica permeable y de calibre normal en todos sus segmentos. No se observa hematomas parietales, flap de disección ni cambios inflamatorios perivasculares. Orígenes de los troncos supraaórticos, tronco celíaco, arteria mesentérica superior, arterias renales y arteria mesentérica inferior permeables y de calibre normal. Tronco de la arteria pulmonar y sus ramas principales de calibre normal, sin trombos. No se logra valorar las ramas segmentarias y subsegmentarias, por artefacto de movimiento respiratorio e insuficiente contraste. Aumento de tamaño del VI hasta aproximadamente 64 mm. Presenta un trombo intracavitario en la región apical de aproximadamente 30 mm. Orígenes de las arterias coronarias normales, con algunas calcificaciones parietales en su trayecto. No se observa linfonodos mediastínicos aumentados de tamaño. Derrame pleural bilateral moderado, mayor a izquierda. Neumotórax leve derecho. Vía aérea principal permeable, con algunas secreciones en el lumen de la tráquea. Tubo traqueal a 32 mm de la carina. Atelectasia parcial de los lóbulos inferiores. Focos de condensación mal definidos en lóbulo superior izquierdo y lóbulos inferiores. Foco condensación periférico en el segmento medial del lóbulo medio. Vidrio esmerilado difuso central en el pulmón derecho. Mínimo enfisema pulmonar. Esqueleto torácico sin lesiones destructivas. Sonda enteral avanzada a abdomen.

Impresión diagnóstica:
Dilatación del VI, con trombo intracavitario apical. Leve neumotórax derecho. Moderado derrame pleural bilateral. Focos de condensación bilaterales. Ateromatosis coronaria.